Descripción de hallazgos: Artefacto de movimiento respiratorio, que limita evaluación del parénquima pulmonar. Árbol traqueo-bronquial principal permeable. Pequeño engrosamiento parietal focal en tráquea anterolateral derecha. No se observan focos de condensación. Se identifican algunos nódulos pulmonares bilaterales sólidos, el de mayor tamaño de 8 mm en segmento apical del lóbulo superior derecho (imagen 91). Engrosamiento septal liso, como signos de congestión. Opacidades lineales periféricas subpleurales, de predominio bibasales, de aspecto atelectásico. Leve de enfisema centroacinar y paraseptal. Bronquiectasias en segmento superior y basal lateral del lóbulo inferior izquierdo. Pericardio sin alteraciones. No se observa derrame pleural significativo. Corazón de tamaño normal. EL tronco de la arteria pulmonar mide 31 mm de diámetro. Escasas placas ateromatosas calcificadas en el arco aórtico y la aorta descendente. Adenopatías paratraqueal inferior derecha e hiliares bilaterales mayores a izquierda de hasta 11 mm. También se observan algunos linfonodos en espacio prevascular. Numerosas lesiones líticas en cuerpos vertebrales. Fractura de la pared posterior del cuerpo vertebral de L1. Aumento de tamaño del lóbulo tiroideo izquierdo. Pequeña hernia hiatal por deslizamiento.
Impresión: Lesiones líticas en cuerpos vertebrales de aspecto indeterminado, Considerar dentro de las posibilidades diagnósticas, implantes secundarios. Nódulos pulmonares bilaterales, de aspecto indeterminado. Engrosamiento septal liso, como signo de congestión pulmonar. Leve enfisema pulmonar. Ateromatosis aórtica y leve dilatación del tronco de la arteria pulmonar. Bocio, que puede ser mejor caracterizado con ecografía. Hernia hiatal.